HALLAZGOS:
Tráquea y bronquios permeables, de calibre conservado. Leve derrame pleural bilateral simétrico con densidad en rango líquido, homogéneo. Atelectasia pasiva en los lóbulos inferiores asociado al derrame y bandas atelectásicas bilaterales subsegmentarias. No se observan focos de condensación sospechoso de neumonía. Grandes vasos mediastínicos de trayecto normal. La aorta ascendente mide 3.7 cm. y la descendente 3 cm. El tronco de la arteria pulmonar principal mide 3 cm. Placas de calcio en la pared aórtica y en arterias coronarias. Corazón aumentado difusamente de tamaño, a expensas principalmente de las aurículas. Leve derrame pericárdico. Linfonodos hiliares y mediastínicos de tamaño normal. No se observan lesiones óseas destructivas.

IMPRESIÓN:
Leve derrame pleural bilateral. Bandas atelectásicas bilaterales. Cardiomegalia. Arterio-esclerosis aórtica y coronaria